TC de tórax

Hallazgos:
Árbol tráqueo-bronquial principal permeable. Tubo endotraqueal con extremo distal a 5 cms de la carina. Atelectasia de ambos lóbulos inferiores y de parte del segmento apicoposterior izquierdo, con broncograma aéreo. Derrame pleural bilateral, de moderada cuantía a izquierda y de leve cuantía a derecha, sin evidencia de tabiques ni captación pleural del contraste.. Esófago con stent cardial de lumen amplio, con sonda en su interior con extremo distal en estómago. Ha disminuido significativamente la colección hidroaérea alrededor del esófago. Actualmente se observa leve cantidad de líquido periesofágico con burbujas de aire y un tubo de drenaje que ingresa al tórax atravesando el hiato esofágico. Tamaño cardiaco en el límite superior de la normalidad. Escasa cantidad de derrame pericárdico. Grandes vasos mediastínicos de trayecto y calibre normales. Aorta con algunas calcificaciones parietales. Catéter yugular interno izquierdo con extremo distal en vena innominada ipsilateral. Vena yugular externa derecha prominente y vena yugular interna ipsilateral no visualizable. Adenopatía paratraqueal izquierda de 11 mm en el eje menor. Adenopatía subcarinal de 11 mm en el eje menor.

Impresión:
Colección mediastínica hidroaérea de significativo menor volumen que en el estudio anterior. Derrame pleural bilateral asociado a atelectasias pasivas con mínimos cambios respecto de examen previo.